TC de tórax

Descripción de hallazgos:
Tráquea y bronquios principales permeables. Tubo de traqueostomía bien posicionado. Vías venosas en vena cava superior. Derrame pleural moderado bilateral con leve disminución. La atelectasia pasiva de los segmentos basales ha disminuido levemente en ambos lóbulos inferiores, se mantiene mayor a izquierda. Nódulo del LSI de 5 mm sin cambios significativos. Aorta y arteria pulmonar de calibre normal. Placas de calcio en aorta y arterias coronarias. Corazón de tamaño normal. Sonda enteral con extremo distal en estomago.

Impresión diagnóstica:
Derrame pleural bilateral con leve disminución. Atelectasia pasiva bibasal mayor a izquierda. Nódulo pulmonar izquierdo de naturaleza indeterminada.